Tomografía computada de tórax
Descripción de hallazgos: Tráquea y bronquios de calibre normal, permeables. No se observan imágenes de condensación. Pequeños nódulos pulmonares de hasta 2 mm en segmento superior del lóbulo inferior derecho (imagen 170) y en el segmento basal anteromedial del lóbulo inferior izquierdo (imagen 203). Pequeños granulomas calcificados de hasta 3 mm bilaterales. Opacidad nodular de morfología poligonal paracisural izquierdo en el lóbulo inferior (imagen 195), con características de linfonodo intrapulmonar. No se observa derrame pleural ni pericárdico. Corazón de tamaño normal. Grandes vasos mediastínicos de calibre y trayecto conservados. Escasas placas ateromatosas en aorta y en troncos supraaórticos No se linfonodos mediastínico mayores de 10 mm. Linfonodos calcificados en mediastino. Pequeña adenopatía pericardiofrénica de 6 mm. Masa en mama derecha de 34 mm, de contornos irregulares y que determina engrosamiento y retracción de la superficie cutánea. Se identifica la presencia algunos linfonodos axilares de morfología redondeada, con uno de mayor tamaño de 13.mm. Lesión ósea expansiva y permeativa que determina disrupción de la cortical ósea del cuerpo esternal. No se identifican otras lesiones óseas agresivas evidentes en el esqueleto torácico.
Impresión: Pequeño nódulos pulmonares, indeterminados. Lesión mamaria derecha de aspecto neoplásico, asociada a adenopatías axilares ipsilaterales. Se sugiere estudiar dirigidamente. Lesión ósea esternal de aspecto metastásico. Pequeña adenopatía pericardio frénica derecha.